Tomografía computada de tórax

Hallazgos:
Tráquea y bronquios principales permeables. Campos pulmonares bien expandidos. No hay nódulos pulmonares, focos de condensación, ni signos de compromiso intersticial. Corazón de tamaño normal. No hay derrame pleural ni pericárdico. La aorta abdominal tiene disminución de su coeficiente de atenuación normal lo que es un signo sugerente de anemia. Calcificación de arterias coronarias. Se identifican adenopatías mediastínicas a nivel de la ventana aortopulmonar de 1,3 cm. También se identifica adenopatía a nivel de la región infraclavicular izquierda de hasta 3,5 cm y en los cortes visibles de abdomen hay numerosas adenopatías, la de mayor tamaño que observo es retroperitoneal paraaóritca izquierda de 3,4 cm.

Impresión:
Numerosas adenopatías mediastínicas, claviculares y abdominales, evaluar dirigidamente, considerar síndrome linfoproliferante. Signos tomográficos de anemia.